TC DE TÓRAX

HALLAZGOS:
Árbol tráqueo-bronquial principal permeable. Grandes vasos mediastínicos de trayecto y calibre normal. Pulmones bien insuflados, sin imágenes de condensación. Nodulo basal posterior izquierdo sin cambios.. Apicoposterior del LSI: 3 mm, sin cambios. Además se visualizaron un nódulo pequeño en los segmentos apical del LSD: 3 mm, sin cambios y superior del LII: 3 mm, también sin cambios No se observa derrame pleural. No se observa linfonodos mediastínicos aumentados de tamaño. Corazón de tamaño normal.

IMPRESIÓN DIAGNÓSTICA:
Nódulos pulmonares sin cambios al comparar con estudio previo.